TC de tórax

Hallazgos:
Árbol traqueo bronquial principal permeable. Opacidades en vidrio esmerilado periféricas que comprometen ambos lóbulos superiores y lóbulo medio. Hacia las bases se observa un patrón reticular intralobulillar, algunas áreas de engrosamiento septal y vidrio esmerilado que se asocian a bronquioectasias y bronquiolectasias por tracción, hallazgos que comprometen en mayor medida la base izquierda. Similares hallazgos se observan en el lóbulo medio. No se observa panalización. No se identifican nódulos sospechosos. Superficies pleurales y pericardio sin alteraciones. Aumento de tamaño de la aurícula izquierda. Grandes vasos mediastínicos de calibre normal. Ateromatosis aórtica. No se observan linfonodos mediastínicos aumentados de tamaño. Secuelas de fractura en el séptimo, octavo, noveno y décimo arco costal derecho. Marcado aumento de la cifosis dorsal. Hernia hiatal por deslizamiento.

Impresión:
Enfermedad pulmonar difusa, con elementos de fibrosis de posible UIP, que puede estar en contexto de enfermedad de base. Esta l en Vidrio esmerilado bilateral, que puede ser de origen inflamatorio o corresponder a fibrosis. Hernia hiatal. Ateromatosis aórtica. Dilatación de aurícula izquierda,